Informe de TC de tórax

Hallazgos:
Tráquea y bronquios fuentes permeables. Secreciones en tráquea y oclusión parcial del bronquio lobar inferior derecho por contenido hipodenso. Atelectasia completa del lóbulo inferior derecho. Progresión de las múltiples imágenes de relleno alveolar confluentes así como de las opacidades nodulares pulmonares bilaterales de distribución centrolobulillar, las cuales en control actual muestran significativa mayor cavitación. Se han agregado nuevos focos de condensación, por ejemplo en el segmento apical del lóbulo superior derecho y uno de mayor tamaño en la língula. También se han agregado pequeños focos de vidrio esmerilado periféricos a los ya existentes, p.ej. en el segmento ápico posterior del lóbulo superior derecho. Persiste leve engrosamiento septal. Enfisema pulmonar paraseptal, sin cambios. Derrame pleural laminar bilateral. Grandes vasos mediastínicos permeables y de calibre conservado. Corazón de tamaño conservado. No han aparecido adenopatías mediastínicas. Catéter yugular derecho con extremo distal en vena cava superior. Sonda enteral avanzada a abdomen. Lesión de estirpe lipomatosa en región escapular derecha, sin cambios.. Resto del estudio sin cambios.

Impresión:
Progresión de los focos de condensación, opacidades de relleno alveolar y nódulos pulmonares bilaterales cavitados, de posible de origen inflamatorio - infeccioso. Atelectasia lobar inferior derecha con signos de obstrucción bronquial por secreciones. Derrame pleural laminar bilateral.